Tomografía computada de tórax
Hallazgos: Tráquea y bronquios permeables y de calibre normal. En la cisura menor se observan dos pequeñas opacidades nodulares, con aspecto de linfonodos, la mayor de ellas de 5 mm. No se observan focos de condensación pulmonar. Superficies pleurales normales. Grandes vasos de configuración y calibre conservado. Calcificaciones en la pared aórtica y en arterias coronarias. Corazón de tamaño normal. Linfonodos mediastínicos levemente prominentes, aunque todos ellos menores de 10 mm. Tiroidectomía parcial. Tiroides remanente (istmo y lóbulo izquierdo) aumentado de tamaño.
Impresión: Linfonodos cisurales derechos. Linfonodos mediastínicos prominentes. Tiroidectomía parcial. Bocio.